TC de tórax
Descripción de hallazgos: Adecuado contraste de arteria pulmonar y ramas principales. No se observa defectos de llene sugerentes de trombos. El tronco de la arteria pulmonar mide 27 mm. Aumento de volumen de la aurícula izquierda. La relación ventrículo derecho-ventrículo izquierdo es menor a 1. Leve aumento de grosor de las paredes del ventrículo izquierdo. Aorta torácica elongada, de calibre conservado, con placas de ateroma mixtas parietales. Linfonodos mediastínicos menores de 10 mm. Vía aérea principal permeable. No se observa focos de condensación ni nódulos pulmonares sospechosos. Fenómenos atelectásicos bibasales y algunas opacidades reticulares en los lóbulos inferiores, inespecíficas. No se observa derrame pleural. Pequeña hernia diafragmática posterior derecha, con contenido adiposo. Tiroides aumentada de tamaño, con algunos nódulos calcificados bilaterales. Esqueleto torácico sin lesiones destructivas.
Impresión: Examen sin evidencias de tromboembolía pulmonar. Bocio nodular. Ateromatosis cálcica aórtica. Dilatación de aurícula izquierda y leve hipertrofia ventricular izquierda.